TC de tórax
Antecedentes Cáncer colorectal. Se dispone de examen previo del 17-4-19 para comparar. Hallazgos. Vía aérea principal permeable. Cambios postquirúrgicos apicales bilaterales. Han aumentado de tamaño las masas pulmonares de los segmentos basales anterior y lateral del lóbulo inferior izquierdo, que actualmente son de 20 x 31 mm y 43 x 15 mm respectivamente y se han cavitado. El resto de los nódulos y masas pulmonares permanecen sin cambios significativos. Corazón de tamaño normal. Pericardio fino. No se observa derrame pleural. Grandes vasos mediastínicos de calibre y trayecto conservados. El tronco de la arteria pulmonar mide 26 mm. Colaterales bronquiales y frénicas de hasta 2 mm. No se identifica linfonodos mediastínicos aumentados de tamaño. Linfonodo de la cadena mamaria interna derecha de 4 mm, sin cambios. No se identifica lesiones óseas infiltrativas ni destructivas. Reservorio de quimioterapia pectoral izquierdo con catéter con extremo distal en aurícula derecha.
Impresión: Aumento de tamaño y cavitación de masas pulmonares del lóbulo inferior izquierdo. Resto del estudio sin variaciones significativas.